TC de tórax
Antecedentes clínicos densidad testicular operado. Control. Se dispone de tomografía computada previa del 24 de febrero del 2018 para comparar. En línea hallazgos. Tráquea y bronquios de calibre normal, permeables. Nódulo sólido de 5 mm subpleural en segmento posterior del lóbulo inferior derecho. Corazón de tamaño normal. Grandes vasos mediastínicos de trayecto y calibre normales.. Calcificación cervical baja probablemente venosa, sin cambios. No se han agregado adenopatías en mediastino. Persisten linfonodos axilares derechos de 15 mm, sin variación. No se han agregado lesiones óseas.
Impresión: Control Ca testicular. Nódulo sólido en lóbulo superior derecho, estable.